TOMOGRAFÍA COMPUTADA DE TÓRAX

HALLAZGOS:
Examen técnicamente adecuado, con buena opacificación de la arteria pulmonar y sus ramas. Defecto de llene en la arteria para el segmento posterior del LID, compatible con tromboembolismo pulmonar. Tronco de la arteria pulmonar de 28 mm de diámetro. Cámaras cardiacas de tamaño conservado, con relación VD/VI < 1. Calcificaciones coronarias y del plano valvular aórtico. No se identifica derrame pericárdico. Ateromatosis cálcica del arco aórtico y aorta descendente. Pequeños linfonodos calcificados paratraqueales inferiores derechos, subcarinales e hiliares derechas. No se observan adenopatías mediastínicas. Derrame pleural laminar derecho. Árbol traqueo-bronquial principal permeable. Tenues opacidades reticulares subpleurales en el segmento basal posterior del LID. Pequeños nódulos calcificados en el LSD y lóbulo medio, de hasta 5 mm, compatibles con granulomas calcificados. No se identifican focos de condensación. No se observan lesiones óseas de aspecto agresivo.

IMPRESIÓN DIAGNÓSTICA:
Tromboembolismo pulmonar agudo de arteria segmentaria de LID, sin signos de sobrecarga ventricular. Derrame pleural laminar derecho. Pequeños nódulos calcificados en el LSD y lóbulo medio, de aspecto benigno. Ateromatosis aortocoronaria.